Tomografía computada de tórax

Hallazgos:
Examen técnicamente adecuado, con buena opacificación de la arteria pulmonar y sus ramas. No se observan defectos de llene en el árbol arterial pulmonar compatibles con trombos. Tronco de la arteria pulmonar de 28 mm de diámetro. Cámaras cardiacas de tamaño conservado, con relación VD/VI < 1. Grandes vasos mediastínicos sin alteraciones. No se observan linfonodos mediastínicos aumentados de tamaño. Leve derrame pleural bilateral. No se identifica de derrame pericárdico. Árbol traqueo-bronquial principal permeable. Pulmones con opacidades difusas en vidrio esmerilado de predominio peribroncovasculares y en el lóbulo medio y en lóbulo superior del pulmón derecho asociado a engrosamiento septal liso bilateral. Atelectasias lineales en ambas en los segmentos posteriores de ambos lóbulos inferiores. No se identifican nódulos pulmonares mayores de 5 mm de diámetro aspecto sospechoso. Esqueleto torácico sin lesiones traumáticas ni destructivas.

Impresión:
Examen sin evidencias de tromboembolismo pulmonar. Opacidades pulmonares en vidrio esmerilado difusas de predominio en el pulmón derecho que pueden es corresponder a hemorragia pulmonar parece menos probable cuadro inflamatorio - Infeccioso. Leve engrosamiento septal liso difuso bilateral que puede estar en contexto de edema .. Leve derrame pleural bilateral.